Tomografía computada de tórax

Hallazgos:
Tráquea y bronquios principales permeables. No se observan focos de condensación pulmonar. Pequeño nódulo menor de 3 mm en la cisura mayor derecha, posiblemente un linfonodo. Aorta y vena cava superior permeable. No se observan adenopatías mediastínicas. Corazón de tamaño normal.

Impresión diagnóstica:
Pequeño nódulo cisural derecho más probablemente benigno